Informe de TC de tórax

Hallazgos:
Examen técnicamente adecuado, con buena opacificación de la arteria pulmonar y sus ramas. Defectos de llene centrales que comprometen desde las ramas principales de la arteria pulmonar y se extienden a distal, comprometiendo la totalidad de las ramas lobares y segmentarias. Se asocian a dilatación del tronco de la arteria pulmonar de hasta 31 mm y sobrecarga de las cavidades derechas con relación VD/VI > 1. Resto de los grandes vasos mediastínicos sin alteraciones. No se observan adenopatías mediastínicas. Vía aérea principal permeable. No identifico focos de condensación. Se identifican lesión quística de 15 mm en lóbulo medio asociado a imagen nodular poligonal de 5 mm. Se observan nódulos sólidos menores a 5 mm, algunos con morfología poligonal en; lóbulo superior derecho (imagen 104, 117,136), lóbulo medio (imagen 142), segmento basal lateral derecho (imagen 132) y lóbulo inferior izquierdo (imagenes 178, 186, 199) No se identifica derrame pleural, derrame pericárdico ni neumotórax. Aumento de tamaño de la tiroides. No se identificó lesiones agresivas en el esqueleto torácico. Nefrolitiasis bilateral de 6 mm/433 UH a derecha y de 3 mm a izquierda.

Impresión:
Tromboembolismo pulmonar bilateral con sobrecarga de las cavidades derechas. Lesión quística en lóbulo medio y múltiples nódulos pulmonares indeterminados. Bocio. Nefrolitiasis bilateral.